Hallazgos:
Árbol tráqueo-bronquial principal permeable. Grandes vasos mediastínicos de trayecto y calibre normal. Bandas atelectasicas en ambos lobulos inferiores. Pequeñas opacidades poligonales en el lobulo medio, de aproximadamente 5 a 6 mm de diámetro, uno de ellos periferico, Tres nodulos de 2 mm en el lobulo inferior izquierdo. Dos nodulos de 4 mm en el lobulo superior izquierdo. No se observa derrame pleural. No se observa linfonodos mediastínicos aumentados de tamaño. Corazón de tamaño normal.

Impresión diagnóstica:
Nodulos pulmonares izquierdos de naturaleza indeterminada . Los nodulos poligonales del lobulo medio posiblemente corresponden a linfonodos intrapulmonares.